HALLAZGOS: Examen técnicamente adecuado, con buena opacificación de la arteria pulmonar y sus ramas. No se observan defectos de llene endovasculares en el árbol arterial pulmonar compatibles con trombos. Tronco de la arteria pulmonar de 26 mm de diámetro. Relación VD/VI < 1. Ambos valores en rango normal. La aorta ascendente mide 29 mm y la descendente mide 24 mm. Tronco venoso braquiocefálico derecho de lumen filiforme, probable trombo en vena cava superior. Abundante circulación colateral por venas intercostales bilaterales hacia el sistema acigos.. No se observan linfonodos mediastínicos aumentados de tamaño. Corazón de tamaño normal. Superficies pleurales y pericardio sin alteraciones. Árbol traqueo-bronquial principal permeable, de paredes levemente engrosadas, tubo endotraqueal a más de 2 cm de la carina. Pulmones parcialmente insuflados, con condensación de segmentos basales posteriores. Esqueleto torácico sin lesiones. Calcificaciones del arco aórtico.
IMPRESIÓN DIAGNÓSTICA: Examen sin evidencias de tromboembolismo pulmonar.